Informe de TC de tórax

Descripción de hallazgos:
Árbol tráqueo-bronquial principal permeable. Pulmones bien insuflados, sin imágenes de condensación ni nódulos. No se observa derrame pleural. No se observa linfonodos mediastínicos aumentados de tamaño. Grandes vasos mediastínicos de trayecto y calibre normal, permeables. La aorta ascendente mide 25 mm, la descendente 18 mm, el tronco de la arteria pulmonar mide 25 mm. Corazón de tamaño normal.

Impresión:
Examen sin hallazgos patológicos.